Informe de TC de tórax
Descripción de hallazgos: Dehiscencia de esternotomía asociado a colección líquida y lesiones erosivas en los bordes óseos compatible con osteomielitis. En la colección se circunscribe a la zona de esternotomía, sin extenderse hacia los comportamientos mediastínicos. Fracturas de asas de alambre de esternotomía. Árbol traqueo bronquial principal permeable. Derrame pleural izquierdo de leve a moderada cuantía. Enfisema pulmonar. Pequeño nódulos sólido de 5 mm de diámetro en el lóbulo superior derecho. En este mismo lóbulo segmento III se observa un nódulo poligonal con aspecto de linfonodo intrapulmonar. Calcificaciones pericárdicas. Cámaras cardiacas de tamaño normal. Ginecomastía.
Impresión diagnóstica: Dehiscencia de esternotomía con signos sugerentes de osteomielitis. Pequeño nódulo pulmonar sólido de naturaleza indeterminada. Derrame pleural izquierdo.